Informe de TC de tórax

Hallazgos:
Pulmones adecuadamente insuflados. No se observan imágenes de condensación ni derrame pleural. Persiste nódulo pulmonar en segmento apical del LSD, descrito en angioTC de tórax del 29.03.11, de menor tamaño, midiendo actualmente 2mm de diámetro. Grandes vasos mediastínicos de trayecto y calibre normal. Catéter de quimioterapia con su extremo distal en vena cava superior. Adeenopatía mediastinica paratraqueal superior izquierda. Ha disminuido de tamaño en comparación con examen previo, de 1,3 a 1,1 cm Silueta cardiaca de tamaño normal.

Impresión diagnóstica:
Nódulo pulmonar derecho con importante disminución de tamaño.